INFORME DE TC DE TÓRAX

DESCRIPCIÓN DE HALLAZGOS:
Se observan múltiples imágenes de densidad metálica a nivel cervical en localización paratraqueal. Engrosamiento bronquial difuso, con algunos focos de impactación mucosa a nivel de ambos lóbulo inferiores. Enfisema paraseptal predominantemente en ápices de lóbulos superiores. Foco de condensación periférico localizado en segmento basal posterior de lóbulo inferior derecho. No se evidencia derrame pleural ni neumotórax. Grandes vasos mediastínicos de calibre y trayecto y conservado. Se evidencia múltiples placas de ateroma calcificado a nivel aórtico. Arteria pulmonar aumentada de calibre de hasta 3,2 cm . Se encuentra permeable, sin evidencias de trombosis. No se evidencias adenopatías mediastínicas. Como hallazgo incidental se evidencia dilatación de la vía biliar intra y extrahepática midiendo esta última hasta aproximadamente 2,3 cm a nivel del hilio hepático. De esta misma manera se evidencia atrofia de parénquima pancreático asociado a dilatación del conducto de Wirsung.

IMPRESIÓN:
Enfisema paraseptal asociado a signos de enfermedad de la via aerea (engrosamiento de paredes bronquiaesl e impactación mucosa a nivel de bronquios segmentarios de lóbulos inferiores). Condensación basal posterior del lóbulo inferior derecho y que puede estar en el contexto de un foco neumónico. Dilatación de la vía biliar intra y extrahepática. Atrofia pancreática con dilatación del conducto de Wirsung. Ateromatosis cálcica de la aorta.